TC de tórax
Hallazgos: Examen limitado por artefacto de movimiento. Árbol tráqueo-bronquial principal permeable. Atelectasia segmentaria del lóbulo medio y de todo el lóbulo inferior derecho, secundario a moderado a severo derrame pleural. En el derrame, a nivel caudal, a nivel de la cúpula diafragmática y anterior, se observa focos densos, irregulares. Desplazamiento mediastínico a izquierda. Bandas atelectásicas basales izquierdas. No se observa derrame pericárdico. Corazón aumentado de tamaño. Válvula protésica mitral. Calcificaciones coronarias. Elongación aórtica con calcificaciones parietales. La aorta ascendente mide 34 mm y el tronco de la arteria pulmonar mide 33 mm. No se observa linfonodos mediastínicos mayores a 10 mm. Algunos linfonodos calcificados hiliares derechos. Sutura metálica esternal. Aplastamiento del cuerpo vertebral de T12. Imagen nodular hipodensa renal derecha, que pudiese corresponder a un quiste, pero que requiere de estudio contrastado para su caracterización. Vesícula biliar con contenido denso, posiblemente barro biliar.
Impresión: Moderado a severo derrame pleural derecho, que condiciona atelectasias pasivas.Focos densos en relación en el derrame, inespecíficos, podrían corresponder a restos hemáticos. Ateromatosis cálcica aorto-coronaria. Dilatación del tronco de la arteria pulmonar. Cardiomegalia.